TC de tórax

Descripción de hallazgos:
Árbol traqueo-bronquial principal permeable. Adyacente a la pared póstero lateral derecha del segmento superior de la tráquea, se observa una estructura aérea, que impresiona estar comunicada al lumen traqueal y podría corresponder a un divertículo. Área de vidrio esmerilado y relleno alveolar, asociado a disminución de volumen, que compromete el segmento basal anterior, lateral y posterior del lóbulo inferior derecho, asociado a moderado derrame pleural ipsilateral. Corazón de tamaño normal, pericardio sin alteraciones. Grandes vasos mediastínicos de trayecto y calibre normales. No se observan linfonodos mediastínicos aumentados de tamaño. Esqueleto torácico sin lesiones traumáticas ni infiltrativas evidentes. Atrofia del parénquima renal derecho y áreas de disminución del grosor cortical izquierdos. Vía venosa central supraclavia derecha, con extremo distal en vena cava inferior.

Impresión diagnóstica:
Foco de vidrio esmerilado y relleno alveolar en lóbulo inferior derecho, asociado a moderado derrame pleural ipsilateral, que pudiera estar en contexto de cuadro infeccioso.